TC de tórax
Hallazgos: Traquea y bronquios permeable, de calibre conservado. No se observan focos de condensación ni nódulos sospechosos. Pequeño granuloma calcificado en el lóbulo inferior derecho. Superficies pleurales normales. Corazón y grandes vasos sin cambios. No se observan adenopatías hiliares o mediastínicas. No se identifican lesiones óseas.
Impresión: Examen sin hallazgos sugerentes de diseminación de su enfermedad al tórax.